Descripción de hallazgos:
Examen técnicamente adecuado, con buena opacificación de la arteria pulmonar y sus ramas. No se observan defectos de llene en el árbol arterial pulmonar compatibles con trombos. Tronco de la arteria pulmonar levemente dilatada, mide 31 mm de diámetro. Cámaras cardiacas sin desviación del septo interventricular y con relación VD/VI < 1. Calcificaciones de vasos coronarios. Dilatación de la aurícula izquierda. Marcapasos tricameral con el extremo distal de dos electrodos en el ápex del ventrículo derecho y el tercero desconectado a nivel de la aurícula derecha. Aumento de electrodo transtricuspídeo en el lumen de ambas cámaras derechas, con un extremo en el espesor de la pared posterior del atrio derecho, sin colecciones adyacentes ni extravasación del medio de contraste. Ateromatosis cálcica aórtica y de vasos supraaórticos. Leve dilatación de la raíz aórtica en la porción sinusal hasta 44 mm. Calcificación de los velos de la válvula aórtica. Catéter PICC line derecho con el extremo distal en vena cava superior. Vena cava superior y venas braquiocefálicas disminuidas de tamaño, posiblemente por secuela de trombosis. Varices adyacentes al esófago distal. Mínimo derrame pleural izquierdo. Árbol traqueo-bronquial principal permeable. Leve engrosamiento bronquial difuso. No se observan imágenes de condensación ni nódulos sospechosos. Leve enfisema pulmonar paraseptal. Retículo subpleural bilateral, más marcado en el segmento lateral del lóbulo medio, donde se acompaña de leve vidrio esmerilado, con algunas bronquiolectasias por tracción bibasales. No se observa panalización. Atelectasias subsegmentarias en la língula. No se observan linfonodos mediastínicos ni hiliares aumentados de tamaño. Esqueleto torácico sin lesiones de aspecto agresivo. Fractura parcialmente consolidada del arco posterior de la séptima costilla izquierda y secuela de fractura del 10º arco costal posterior derecho. Hernia hiatal por deslizamiento. Aumento de tamaño de la glándula tiroides. Hígado de contornos nodulares y prominencia de cisuras, con crecimiento relativo de los segmentos laterales. Moderada ascitis.

Impresión:
Examen sin evidencias de tromboembolismo pulmonar. Signos de enfermedad intersticial difusa con algunos elementos de fibrosis, con patrón de probable UIP. Mínimo derrame pleural izquierdo. Leve enfisema pulmonar. Desconexión de electrodo de marcapasos y fragmento de electrodo cámaras derechas. Ateromatosis cálcica aortocoronaria y de vasos supraaórticos. Dilatación de raíz aórtica. Hernia hiatal. Bocio difuso. Daño hepático crónico asociado a signos de hipertensión portal.